Informe de TC de tórax

Hallazgos:
Vía aérea central permeable. Leve engrosamiento de las paredes bronquiales, mayor hacia las bases. Focos de vidrio esmerilado asociado a pequeños quistes de predominio subpleural y con gradiente ápico basal. Enfisema paraseptal y leve y centro acinar moderado. No se observan focos de condensación. Engrosamientos pleuroparenquimatosos apicales y nodulares en el aspecto posterior de ambos lóbulos superiores. Lesión cavitada de pared gruesa e irregular que interrumpe el recorrido de estructuras bronquiales y vasculares en el segmento anterior y lateral del lóbulo inferior derecho que mide 37 x 30 mm, aspecto neoplásico. No se observan otros nódulos mayores de 5 mm. Derrame pleural laminar izquierdo. Corazón de tamaño normal. No se observa derrame pericárdico. Grandes vasos mediastínicos de trayecto y calibre normales. Placas ateroma cálcicas en el arco aórtico. Adenopatías supraclaviculares de hasta 11 mm, paratraqueales superiores e inferiores derechas de hasta 10 mm, subcarinales de hasta 24 mm e hiliares de hasta 9 mm. Hígado con algunos signos de daño hepático común y lesiones hipodensas en ambos lóbulos, parcialmente caracterizable estudio sin contraste. Vesícula biliar con contenido de densidad grasa, compatible con cálculos. Medio de contraste en la vía urinaria excretora, probablemente en contexto de estudio contrastado previo.

Impresión:
Lesión cavitada de aspecto neoplásico en el lóbulo inferior derecho de las características descritas, asociado a múltiples adenopatías cervicales, mediastínicas e hiliares. Signos de enfermedad pulmonar difusa asociada a tabaco con patrón tipo DIP. Engrosamiento pleuroparenquimatoso nodular en lóbulos superiores, que puede tener contexto de fibroelastosis. Moderado enfisema pulmonar. Derrame pleural laminar izquierdo. Lesiones focales hepáticas parcialmente caracterizables en este estudio no contrastado, de naturaleza indeterminada. Signos de daño hepático crónico. Colecistolitiasis.